Informe de TC de tórax
Hallazgos: Tráquea y bronquios principales permeables. No se observan bronquiectasias. En el parénquima no se visualizan focos de condensación ni signos de enfermedad intersticial. Pequeña opacidad nodular en el lóbulo inferior derecho de 4 mm, de aspecto benigno. Superficies pleurales normales. En el mediastino los grandes vasos presentan configuración y calibre conservado. Corazón de tamaño normal. No se observan linfonodos hiliares o mediastínicos aumentados de tamaño.
Impresión: Examen sin hallazgos significativos.